INFORME DE TC DE TÓRAX

HALLAZGOS:
Adecuado contraste en arteria pulmonar y ramas principales. No se observa defectos de llene sugerentes de trombo en arteria pulmonar ni ramas principales. Arteria pulmonar mide 2 cm. a nivel de la bifurcación. Corazon de forma normal, de tamaño en limite alto. No se observa derrame pericardico. Relacion VD:VI menor a 1. Traque y bronquios principales permeables, de calibre conservado. Pulmones levemente hipoinsuflados. No se observa focos categoricos de condensación. bandas atelectásicas lineales bibalsales. No se observa masas pulmonares. No se observa derrame pleural ni neumotórax. No se observa adenopatias mediastínicas.

IMPRESIÓN DIAGNÓSTICA:
Examen sin evidencias de tromboembolismo pulmonar. Bandas atelectásicas lineales bibasales.